Tomografía computada de tórax
Descripción de hallazgos: Se obtiene contraste adecuado de la arteria pulmonar y sus ramas. Tronco de la arteria pulmonar de calibre normal. No se observa defectos de llene sugerentes de trombo. Árbol tráqueo-bronquial principal permeable. Grandes vasos mediastínicos de trayecto y calibre normal. Placas de ateroma en las paredes aorticas, una de ellas ulcerada a nivel del arco. Extensa opacidad periférica en vidrio esmerilado en el lobulo superior izquierdo, limitada hacia medial por una banda atelectásica con bronquios permeables en su espesor. Imágenes aisladas de enfisema centrolobulillar, No se observa derrame pleural. No se observa linfonodos mediastínicos aumentados de tamaño. Corazón de tamaño normal.
Impresión diagnóstica: Examen sin evidencias de TEP. Ateromatosis aortica. La imagen del lobulo superior izquierdo puede corresponder a un foco de neumopatía infecciosa en evolución. La banda atelectasica con bronquios en su espesor se ha descrito como manifestación atípica de neumonia organizada.